Tomografía computada de tórax
Hallazgos: Examen limitado por artefacto movimiento, mayor hacia las bases pulmonares. Árbol traqueo-bronquial principal permeable. Extensas opacidades parenquimatosas en vidrio esmerilado, difusas y bilaterales, con algunos focos de condensación en lóbulos inferiores. Pequeña imagen quística de 16 mm en el segmentos basal posterior del lóbulo inferior izquierdo. Enfisema paraseptal leve. No se observa derrame pleural. Corazón de tamaño normal. Superficie pericárdica sin alteraciones. Placas de ateroma calcificadas en arterias coronarias. Grandes vasos mediastínicos de calibre normal. El tronco de la arteria pulmonar mide 28 mm. Placas de ateroma calcificadas aórticas. Adenopatía subcarinal de hasta 13 mm y paratraqueales inferiores derechas calcificadas. Esqueleto torácico no se observan lesiones óseas destructivas. Barras y tornillos de fijación en la columna torácica y lumbar. Hernia hiatal con ascenso del fondo gástrico. Densidad hepática disminuida en forma difusa. Colecistolitiasis.
Impresión: Extensas opacidades en vidrio esmerilado bilaterales, con algunos focos de condensación en lóbulos inferiores, de apariencia indeterminada, por lo que los hallazgos son inespecíficos para neumonía COVID 19. Enfisema paraseptal. Adenopatías subcarinal y paratraqueales. Ateromatosis aórtica y de arterias coronarias. Hernia hiatal con ascenso del fondo gástrico. Esteatosis hepática. Colecistolitiasis.